Informe de TC de tórax
Antecedentes clínicos de Ca renal en etapificación. Hallazgos. Tráquea y bronquios permeables. Leve engrosamiento peribronquial bilateral. Moderado enfisema centrolobulillar pulmonar bilateral. Retículo subpleural pulmonar bilateral. Engrosamiento intersticial peribroncovascular en ambas bases con alguna líneas septales periféricas en ambos lóbulos inferiores. Múltiples nódulos pulmonares bilaterales de hasta a 17 mm el mayor imagen 219. No se identifican áreas de condensación. No se observa derrame pleural. Corazón aumentado de tamaño expensa cavidades izquierdas. Arteria pulmonar de 29 mm. Aorta de calibre y trayecto normales, con placa ateroma calcificadas en las paredes, al igual que en origen de tronco vasculares supraaórticos. No se identifican adenopatías mediastínicas. No se observan lesiones óseas destructivas. Leves degenerativo de la columna dorsal.
Impresión diagnóstica: Control Ca renal en etapificación. Nódulos pulmonares bilaterales que probablemente correspondan a implantes secundarios. Moderado enfisema pulmonar bilateral asociado a enfermedad pulmonar intersticial con fibrosis. Signos de congestión pulmonar. Cardiomegalia a expensa cavidades izquierdas. Ateromatosis aórtica y de troncos vasculares supraaórticos.